INFORME DE TC DE TÓRAX
DESCRIPCIÓN DE HALLAZGOS: Se ha instalado un catéter de drenaje en la colección mediastínica retroesternal que ingresa desde la región cervical. Se ha drenado gran parte de esta colección descrita previamente y el área ha sido reemplazada por aire. La colección mediastínica derecha se encuentra comunicada con esta zona, sin embargo, sólo se ha drenado parcialmente y contiene una burbuja aérea en su interior. Actualmente mide 6.8 x 1.9 cm. en el eje axial. El foco de condensación persiste sin cambios significativos. También persisten los nódulos y masas pulmonares bilaterales. Derrame pleural marginal bilateral. Corazón y grandes vasos sin variaciones. Escasa cantidad de aire en la región cervical.
IMPRESIÓN: Drenaje de gran parte de la colección retroesternal visualizada en estudio anterior. Persistencia de la colección mediastínica derecha, comunicada con la colección retroesternal. Eventualmente puede instalarse un drenaje con el paciente en prono. Foco de condensación y nódulos pulmonares sin variaciones. Derrame pleural marginal bilateral.